TOMOGRAFÍA COMPUTADA DE TÓRAX
HALLAZGOS: Tráquea y bronquios de calibre normal, permeables. No se identifica lesiones nodulares pulmonares sospechosas ni áreas de condensación. Superficie pleural lisa, sin derrame. Corazón de tamaño normal. Arteria pulmonar de calibre normal. Aorta de calibre y trayecto normales. No se identifica adenopatías mediastínicas ni axilares. Pequeña hernia hiatal por deslizamiento. No se identifica lesiones óseas de carácter destructivo.
IMPRESIÓN: Pequeña hernia hiatal por deslizamiento.